DESCRIPCIÓN DE HALLAZGOS:
Se logra adecuada opacificación de la arteria pulmonar, la que es de calibre normal, a nivel de su tronco principal. No se identifican defectos de llene endoluminales sugerentes de trombos. Los vasos mediastínicos de configuración hahitual, no se observan linfonodos aumentados de tamaño a ese nivel. El árbol tráqueo bronquial se observa permeable. Pulmones hipoinsuflados. No se observan focos de condensación pulmonar. No hay evidencias de derrame pleural ni neumotórax. Corazón de tamaño normal.

IMPRESIÓN DIAGNÓSTICA:
Examen negativo para tromboembolismo pulmonar actual.